Descripción de hallazgos: Árbol traqueo-bronquial principal permeable. Evaluación del parénquima pulmonar limitada por artefacto de movimiento e hipoinsuflacion. En estas condiciones no se observan focos de condensación. Se observan dos pequeños nódulos sólidos, el mayor mide 2 mm y se ubica en el segmento anterior del LSD, en situación subpleural. En ambas bases pulmonares se observa opacidad en vidrio esmerilado subpleural, asociado a dudosas bronquilectasias por tracción y pequeños quistes subpleurales, de hasta 10 mm. Bandas atelectásicas subsegmentarias bibasales y atelectasia parcial del segmento superior del LII. Superficies pleurales y pericardio sin alteraciones. Corazón aumentado de tamaño. No se observa derrame pericárdico. Grandes vasos mediastínicos de trayecto normal. A nivel de la porción proximal del arco aórtico, se aprecia aneurisma sacular, el cual se extiende desde la porción tubular de la aorta ascendente y hasta la porción ístmica de la aorta descendente, mide 80 x 32 x 45 mm en sus diámetros longitudinal, anteroposterior y transverso respectivamente. Presenta un lumen que se extiende desde la emergencia del tronco arterial braquiocefalico hasta el origen de la arteria subclavia izquierda y mide 45 mm de diámetro mayor. No genera obstrucción de los orígenes de los grandes vasos supraorticos y en la periferia se observa imagen hipodensa de 43 x 23 x 18 mm en sus diámetros mayores, compatible con trombo. Raíz aortica y orígenes de las arterias coronarias sin alteraciones evidentes en este estudio no angiografico. Escasas placas cálcicas en las arterias coronarias. Se aprecia dilatación del tronco de la arteria pulmonar, de hasta 45 mm.. No se observan linfonodos mediastínicos aumentados de tamaño. Esqueleto torácico sin lesiones.
Impresión: No se observan hallazgos sugerentes de diseminación secundaria en el tórax. Aneurisma sacular parcialmente trombosado dependiente del arco aórtico, según lo descrito. Cardiomegalia. Dilatación del tronco de la arteria pulmonar que sugiere hipertensión pulmonar.